Tomografía computada de tórax

Hallazgos:
Se realiza adquisición helicoidal desde los ápices pulmonares, previo y posterior a la administración de medio de contraste endovenoso. Se obtiene adecuada opacificación de aorta torácica, así como de arteria pulmonar y sus ramas hasta al nivel segmentario. Aorta y troncos supraaórticos principales permeables. Anillo valvular: 28 mm. La porción sinusal mide 41 cm de diámetro. La unión sinotubular mide 31 mm. La porción tubular de la aorta ascendente mide 35 mm. Aorta descendente: 25 mm Aorta abdominal: 19 mm El tronco de la arteria pulmonar mide 33 mm de diámetro. No se identifican defectos de llene a nivel de arterias pulmonares sugerentes de tromboembolismo. Árbol traqueo bronquial principal permeable y de calibre normal. Corazón de tamaño normal. No se identifica derrame pericárdico. No observo adenopatías mediastínicas. Finas bandas atelectásicas bilaterales. No observo focos de condensación. No observo derrame pleural ni neumotórax.

Impresión:
Leve dilatación de la raíz aórtica según lo descrito. Aumento de calibre del tronco de la pulmonar.